Tomografía computada de tórax
Descripción de hallazgos: Tráquea y bronquios permeables y de calibre normal. Parénquima pulmonar de estructura normal, sin foco de condensación ni nódulos. Grandes vasos de configuración y calibre normales. Corazón de tamaño normal. Linfonodos mediastínicos sin alteraciones. Pequeño cálculo renal izquierdo de 3 mm.
Impresión: Tomografía de tórax sin hallazgos patológicos. Litiasis renal izquierda.